INFORME DE TC DE TÓRAX
Antecedentes clínicos de enfermedad pulmonar fibrosante en control. Se dispone de tomografía computada previa del 6 de marzo del 2018 para comparar. Hallazgos. Tráquea y bronquios permeables. Resolución parcial del compromiso de enfermedad la vía aérea distal y de impactación mucosa respecto del estudio previo. No se identifican áreas de condensación en la actualidad. Persisten áreas de fibrosis focal de distribución cortical asociado bronquiolectasias en ambas bases pulmonares, língula y aspecto anterior del ambos lóbulos superiores. Leve enfisema paraseptal, sin cambios. No se han agregado lesiones nodulares pulmonares. No se observa derrame pleural. Corazón de tamaño normal. Arteria pulmonar de calibre conservado. Aorta de calibre y trayecto normales, con leve ateromatosis sin variación. Tronco vasculares supraaórticos de calibre conservado. No se observan adenopatías en mediastino ni axilar. Pequeña hernia hiatal, sin variación. No se han agregado lesiones óseas. Quiste cortical simple renal izquierdo.
IMPRESIÓN: Enfermedad pulmonar intersticial con áreas de fibrosis que no ha variado respecto del control previo. Resolución parcial de enfermedad la vía aérea pequeña. Leve enfisema pulmonar sin cambios. Resto sin variación.